TC DE TÓRAX

DESCRIPCIÓN DE HALLAZGOS:
Árbol tráqueo-bronquial principal permeable. Grandes vasos mediastínicos de trayecto y calibre normal. Placas de ateroma en la pared aórtica. Pulmones bien insuflados, sin imágenes de condensación. Cuatro pequeñas opacidades nodulares no mayores de 3 mm, posiblemente benignas. No se observa derrame pleural. No se observa linfonodos mediastínicos aumentados de tamaño. Corazón de tamaño normal. Nódulos hipodensos tiroideos bilaterales, el mayor de ellos de 13 mm a derecha.

IMPRESIÓN:
Pequeñas opacidades nodulares pulmonares, posiblemente benignas. Nódulos tiroideos. Aterosclerosis aórtica.